Descripción de hallazgos: Tráquea y bronquios principales permeables. No se identifican imágenes de condensación ni nódulos pulmonares sospechosos. Superficies pleurales y pericardio sin alteraciones. Grandes vasos mediastínicos de calibre y trayecto conservados. Corazón de tamaño normal. No se identifican linfonodos mediastínicos aumentados de tamaño. Esqueleto torácico sin lesiones de aspecto destructivo ni infiltrativo evidentes.
Impresión: Examen sin hallazgos patológicos.